HALLAZGOS: Numerosos nódulos pulmonares bilaterales, de distintos tamaños, el mayor de 14 mm de diámetro en el segmento superior del lóbulo inferior derecho. Bronquiectasias cilíndricas y varicosas en el segmento ápico-posterior del lóbulo superior izquierdo con áreas de mayor transparencia en el parénquima pulmonar adyacente compatible con secuelas de bronquiolitis obstructiva. No se observan linfonodos mediastínicos aumentados de tamaño. Cámaras cardiacas de tamaño normal. Grandes vasos mediastínicos sin alteraciones salvo algunas placas calcificadas en las paredes aórticas. Cámaras cardiacas de tamaño normal. Nódulo hipodenso de 10 mm de diámetro en el lóbulo tiroideo izquierdo. Nódulo de 17 mm de diámetro con centro hipodenso, adyacente a la pared posterior del lobulo tiroideo derecho.
IMPRESIÓN: Nódulos pulmonares bilaterales compatibles con metástasis. Bocio multinodular.